DESCRIPCIÓN DE HALLAZGOS: Tubo de traqueostomía con extremo a 33 mm de la carina. En la tráquea inmediatamente distal se observa contenido con densidad de partes blandas ocupando parcialmente el lumen. Llegando a disminuir el diámetro en un 50%. Condensación y atelectasia de ambos lóbulos inferiores, con compromiso parcial a derecha y completo a izquierda. Derrame pleural bilateral de moderada cuantía, mayor a izquierda. No se observa derrame pericárdico. Corazón de tamaño normal. Aumento del calibre de la aorta ascendente hasta 40 mm. Tronco de la arteria pulmonar de calibre normal. No se observan linfonodos mediastínicos aumentados de tamaño. Algunos linfonodos se encuentran calcificados. Falta de visualización del lóbulo tiroideo izquierdo. Correlacionar con antecedentes. Esqueleto torácico sin lesiones. Nódulos hipodensos en ambos riñones, que pueden corresponder a quistes.
IMPRESIÓN DIAGNÓSTICA: Ocupación parcial del calibre traqueal por contenido que podría corresponder a un molde mucoso. Condensación y atelectasias bilaterales. Derrame pleural bilateral.